Descripción de hallazgos: Tercio distal de la tráquea, bronquio principal izquierdo, muñón bronquial del lóbulo inferior derecho y bronquiectasias cilíndricas del lóbulo medio con secreciones. Estenosis del tercio medio de la tráquea sin cambios. Signos de lobectomía inferior derecha. El foco de condensación del lóbulo medio que se controla se ha resuelto, en su lugar se observa tenue esmerilado y bandas atelectásicas. Se han hecho evidentes bronquiectasias cilíndricas en lóbulo medio, ya descritas. No se observa nódulos sospechosos. No se identifica derrame pleural. Leve enfisema pulmonar paraseptal, de similar extensión. Corazón tamaño normal. Ateromatosis cálcica coronaria. No se observa derrame pericárdico Grandes vasos mediastínicos permeables y de calibre conservado. Leve dilatación de arterias bronquiales hasta 3 mm, se dirigen al hilio pulmonar derecho, también de otras colaterales sistémicas derechas más pequeñas. No se observa linfonodos mediastínicos aumentado de tamaño. Esqueleto torácico sin lesiones traumáticas ni destructivas. Glándula tiroides con pequeños nódulos bilaterales, sin cambios. Quiste renales bilaterales de aspecto simple, sin cambios.
Impresión: Resolución del foco de condensación del lóbulo medio. Bronquiectasias en lóbulo medio, algunas con contenido mucoso. Enfisema pulmonar. Estenosis traqueal. Nódulos tiroideos. Colaterales sistémico - pulmonares derechas.